TC DE TÓRAX

HALLAZGOS:
Árbol traqueo-bronquial principal permeable. Pulmones hipoinsuflados. Nódulos pulmonares bilaterales (5), el mayor de 7 mm en el segmento medial del lóbulo medio. Derrame pleural bilateral leve, mayor a derecha y atelectasias pasivas subsegmentarias basales derechas. Pericardio sin alteraciones. Corazón de tamaño normal. Ateromatosis aórtica. Calcificaciones en hilio derecho y lóbulo inferior derecho. Grandes vasos mediastínicos de trayecto y calibre normales. No se observan linfonodos mediastínicos aumentados de tamaño. Esqueleto torácico sin lesiones traumáticas ni infiltrativas evidentes. Nódulo tiroídeo izquierdo de 6 mm.

IMPRESIÓN DIAGNÓSTICA:
Nódulos pulmonares bilaterales que podrían corresponder a compromiso secundario. Derrame pleural bilateral leve, mayor a derecha y atelectasias pasivas subsegmentarias basales derechas. Ateromatosis aórtica. Nódulo tiroídeo izquierdo.